INFORME DE TC DE TÓRAX
HALLAZGOS: Árbol tráqueo-bronquial principal permeable. Pulmones bien insuflados, sin imágenes de condensación. No se observan nódulos pulmonares mayores de 4 mm. Grandes vasos mediastínicos de trayecto y calibre normal. Placas de ateroma calcificadas en arco aórtico, aorta descendente y vasos supra-aórticos. No se observa derrame pleural. No se observa linfonodos mediastínicos aumentados de tamaño. Corazón de tamaño normal. Cambios degenerativos dorsales multisegmentarios. Lesiones osteolíticas de borde esclerótico, de aspecto no agresivo en ambas escápulas, la de mayor tamaño a izquierda mide 8 mm. Pequeño foco de enostosis en el séptimo cuerpo vertebral dorsal. Pequeña calcificación mamaria derecha.
IMPRESIÓN: Sin evidencia de diseminación secundaria. Ateromatosis aortica.